TC de tórax

Hallazgos:
Árbol tráqueo bronquial principal permeable. No se identifican focos de condensación, ni nódulos de aspecto sospechoso. No se observa derrame pleural. Pericardio sin alteraciones. Corazón de tamaño normal. Grandes vasos mediastínicos de trayecto y calibre normales. Tejido tímico remanente en espacio pre vascular. No se observan linfonodos mediastínicos aumentados de tamaño. Esqueleto torácico sin lesiones traumáticas ni infiltrativas evidentes.

Impresión diagnóstica:
Control de Ca CU etapa IV, sin evidencias de diseminación intra torácica